Hallazgos:
Examen limitado por movimiento respiratorio y escasa insuflación. Tráquea y bronquios principales permeables. No se identifican focos de condensación ni masas pulmonares. Opacidades pulmonares subpleurales bilaterales, con tenues calcificaciones, que pudieran ser de origen cicatricial. Derrame pleural bilateral leve con algunas atelectasias subsegmentarias en ambos lóbulos inferiores. Corazón de tamaño normal. Calcificaciones en el plano valvular aórtico y del anillo mitral. Calcificaciones en vasos coronarios. No se observa derrame pericárdico. Grandes vasos mediastínicos de calibre conservado. Placas parietales calcificadas en aorta y troncos supraaórticos. Linfonodos mediastínicos menores de 10 mm. Esqueleto torácico sin lesiones agresivas evidentes.

Impresión:
Estudio limitado para etapificación de pequeños nódulos pulmonares. El resto del estudio no muestra signos de compromiso secundario de primario conocido. Ateromatosis aortocoronaria y de vasos supraaórticos. Leve derrame pleural bilateral.